TC de tórax

Hallazgos:
Árbol tráqueo-bronquial principal permeable. No se observa imágenes de condensación. Nódulo sólido de 4 mm en el segmento anterior del lóbulo superior derecho (imagen 115). No se observa derrame pleural. Superficies pleurales y pericardio sin alteraciones. Grandes vasos mediastínicos de trayecto y calibre normal. Corazón de tamaño normal. No se observa linfonodos mediastínicos aumentados de tamaño. Pequeño nódulo hipodenso en el lóbulo tiroideo izquierdo. No se observa lesiones óseas de aspecto agresivo.

Impresión:
Pequeño nódulo pulmonar derecho, de naturaleza indeterminada.